Informe de TC de tórax
Hallazgos: Examen técnicamente adecuado, con buena opacificación de la arteria pulmonar y sus ramas. No se observan defectos de llene endovasculares en el árbol arterial pulmonar compatibles con trombos. Tronco de la arteria pulmonar de 28 mm de diámetro. Relación VD/VI < 1. Ambos valores en rango normal. Discreta dilatación de la aorta ascendente de hasta 38 mm de calibre. Ateromatosis aortocoronaria con presencia de algunas ulceras ateroescleróticas dispersas de la aorta descendente no complicadas. Corazón aumentado de tamaño a expensas de la dilatación de todas sus cámaras. Cambios postquirúrgicos de by-pass coronario. Leve derrame pericárdico. Algunos linfonodos paratraqueales derechos de hasta 15 mm. Árbol traqueo-bronquial principal permeable. Discreto engrosamiento peribronquial bilateral, de predominio perihiliar. Leve engrosamiento septal asociado a la presencia de opacidades en vidrio esmerilado bilaterales hacia las zonas de declive. No se observan focos de condensación ni nódulos de aspecto sospechoso. Leve derrame pleural bilateral, mayor a derecha. Esqueleto torácico sin lesiones óseas destructivas. Cambios postquirúrgicos de esternotomia con suturas metálicas continuas. Nódulos tiroideos derechos de aspecto heterogéneo, de 19 y 26 mm.
Impresión diagnóstica: Examen negativo para tromboembolismo pulmonar. Signos de congestion pulmonar y leve derrame pleural bilateral mayor a derecha. Cardiomegalia y leve derrame pericárdico. Ateromatosis aortocoronaria. Nódulos tiroideos derechos.